TC DE TÓRAX
HALLAZGOS: Vía aérea principal permeable. Engrosamiento de las paredes bronquiales y algunas bronquiectasias cilíndricas en lóbulos superiores. Opacidades peribroncovasculares en vidrio esmerilado en lóbulos superiores. Pequeño foco de relleno alveolar peribroncovascular en el segmento basal medial del lóbulo inferior derecho. Derrame pleural derecho leve y laminar izquierdo. Grandes vasos mediastínicos de calibre conservado. Calcificaciones parietales aórticas en arco y aorta descendente. No se observa compromiso ateromatoso significativo de la raíz aórtica ni de la aorta ascendente. Corazón de tamaño no valorable. No se observa derrame pericárdico. Calcificaciones coronarias. No se observa adenopatías mediastínicas. Calcificación difusa de la pared vesicular. Esqueleto torácico sin lesiones destructivas.
IMPRESIÓN: Bronquiectasias bilaterales. Pequeño foco de condensación del lóbulo inferior derecho y opacidades en vidrio esmerilado en los lóbulos superiores, de aspecto inflamatorio. Derrame pleural leve derecho y laminar izquierdo. Ateromatosis aortocoronaria. Vesícula en porcelana.